INFORME DE TC DE TÓRAX
ANTECEDENTES CLÍNICOS: Examen preoperatorio. Enfermedad de tres vasos.
HALLAZGOS: Tráquea y bronquios permeables. Secreciones traqueobronquiales. Enfisema pulmonar leve en los lóbulos superiores. No se observan focos de condensación o nódulos mayores de 5 mm. Banda atelectásica en la língula. No se observa derrame pleural. Aorta torácica de trayecto y calibre conservado. Placas de calcio en la raíz aórtica, el cayado y aorta descendente. En la región tubular de la aorta no se observan placas de calcio. Calcificaciones en arterias coronarias. Corazón de tamaño normal. Leve cantidad de líquido pericárdico. No se observan adenopatías hiliares o mediastínicas.
IMPRESIÓN: Enfisema pulmonar. Aterosclerosis aórtica y coronaria.